Hallazgos: Árbol traqueo- bronquial principal permeable. Focos de condensación de morfología triangular, de base pleural y densidad heterogénea en los segmentos lateral del lóbulo medio, basal lateral del lóbulo inferior derecho y basal anteromedial del lóbulo inferior izquierdo. Engrosamiento septal y peribronquial algo nodular en el lóbulo medio y lóbulo inferior derecho. Enfisema paraseptal de predominio en lóbulos superiores. Foco de enfisema subpleural de aproximadamente 80 mm en lóbulo inferior derecho. Nódulos sólidos pulmonares bilaterales de distribución aleatoria, de distintos tamaños, el mayor 7 mm en el segmento anterior de lóbulo superior derecho. Fino retículo subpleural bilateral, con leve predominio basal. Derrame pleural derecho laminar. Leve derrame pericárdico. Corazón de tamaño normal. Grandes vasos mediastínicos de trayecto y calibre normales. El tronco de la arteria pulmonar mide 21 mm. Defectos de llene centrales en rama para el segmento anterior del lóbulo superior derecho, compatible con trombo. Otro defecto de llene para el segmento basal lateral del lóbulo inferior derecho y en la rama para el segmento lingular, en este estudio no angiográfico. Adenopatías mediastínicas paratraqueales inferiores bilaterales, subaórticas y subcarinales de hasta 11 mm. Tejido con densidad partes blandas en el hilio derecho, que se extiende rodeando las estructuras broncovasculares del lóbulo inferior. Esqueleto torácico sin lesiones traumáticas ni destructivas.
Impresión: Focos de condensación bilaterales compatibles con infartos pulmonares. Signos de tromboembolismo pulmonar segmentario bilateral, sin signos de sobrecarga del VD. Compromiso intersticial nodular de lóbulo medio y lóbulo inferior derecho, que puede corresponder linfangitis carcinomatosa. Nódulos pulmonares bilaterales de naturaleza indeterminada. Enfisema pulmonar. Enfermedad pulmonar intersticial fibrosa leve. Adenopatías mediastínicas. Tejido de partes blandas hiliar derecho, que puede ser neoplásico o corresponder a conglomerado de adenopatías. Derrame pleural derecho laminar y leve derrame pericárdico.